TC de tórax
Descripción de hallazgos: Árbol traqueo-bronquial principal permeable. Pulmones adecuadamente insuflados, sin imágenes de condensación ni nódulos sospechosos. Pequeño nódulo pulmonar calcificado en el lóbulo medio, benigno. Superficies pleurales lisas, no se observa derrame pleural. Corazón de tamaño normal. Pericardio sin alteraciones. Grandes vasos mediastínicos permeables. No se observa linfonodos mediastínicos aumentados de tamaño. Esqueleto torácico sin lesiones traumáticas ni destructivas. Nódulo mamario derecho sólido de 29 x 21 x 25 mm, con algunas calcificaciones en el cuadrante superior externo, que en su aspecto más posterior contacta el borde lateral del músculo pectoral mayor, con un fino plano de clivaje adiposo. Se reconoce un segundo nódulo, de bordes irregulares, en el cuadrante superior interno, de 21 x 17 x 16 mm en los mismos diámetros. Adenopatía axilar derecha de 13 mm.
Impresión: Nódulos mamarios compatibles con diagnóstico de referencia Adenopatía axilar derecha.